Tomografía computada de tórax

Descripción de hallazgos:
Flap de diseccion que se origina en aorta toracica descendente, caudal a emergencia de arteria subclavia izquierda, extendiendose a aorta abdominal hasta arteria iliaca externa derecha. Presenta numerosos puntos de reentrada. Del lumen verdadero se originan tronco celiaco, arterias mesenterica superior e inferior y ambas arterias renales. El diametro de la aorta toracica descendente (4,2 cm) y de la aorta abdominal proximal (2,6 cm. a nivel de las arterias renales) es mayor que lo habitual, lo que traduce cierto grado de dilatacion. Flap de diseccion en arteria mesenterica superior, no existe una clara comunicacione entre el flap de diseccion y su origen en aorta abdominal. Un area periferica en arteria hepatica comun - propia, distal a la emergencia de arteria hpatica izquierda, pudiera corresponder a un hematoma intramural o a un trombo mural. Algunas placas ateromatosas calcicas parietales sin areas de estenosis significativas en arco aortico, aorta descendente y y abdominal de escasa cuantia, tronco celiaco, arteria renal izquierda. Cardiomegalia. Algunas calcificaciones que siguen distribucion arterial en segmento anterior del lobulo superior derecho, inespecificas. Condensacion bibasal subsegmentaria. Leve derrame pleural bilateral, laminar. Cateter venoso central yugular derecho, con extremo distal en vena cava superior. Quistes renales bilaterales de aspecto simple de hasta 3 cm a izquierda. Aumento de volumen prostatico. Algunos diverticulos de colon, sin evidencias de complicacion actual.

Impresión:
Diseccion aortica originada desde origen de aorta descedente extendiendose hasta arteria iliaca externa derecha, con arteria viscerales principales originadas del lumen real, con diametro aortico de leve mayor cuantia respecto a estudio previo, compatible con leve dilatacion. Flap de diseccion en arteria mesenterica superior, sin variacion. Pequeño defecto parietal en arteria hepatica propia, no visible en control previo. Resto del estudio sin cambios significativos.